Informe de TC de tórax

Descripción de hallazgos:
Árbol traqueobronquial principal permeable. No se observa focos de condensación ni nódulos pulmonares. Superficies pleurales y pericardio sin alteraciones Corazón de tamaño normal. Grandes vasos mediastínicos sin alteraciones. Linfonodos mediastínicos de tamaño normal. No se observan lesiones de aspecto infiltrativo en esqueleto torácico.

Impresión diagnóstica:
Sin evidencias de diseminación en el tórax.